Tomografía computada de tórax
Descripción de hallazgos: Artefacto de movimiento. Pulmones poco insuflados. Vía aérea central permeable. Nódulos pulmonares de hasta 3 mm en el segmento apicoposterior del lóbulo superior izquierdo. Atelectasia parcial de los lóbulos inferiores. Moderado derrame pleural bilateral, mayor a derecha. No se observa neumotórax. Grandes vasos mediastínicos de calibre normal. Corazón de tamaño conservado. Linfonodos cervicales inferiores, paratraqueales superiores e inferiores bilaterales y subcarinales levemente aumentados de tamaño hasta 12 mm en la región subcarinal.
Impresión: Moderado derrame pleural bilateral asociado a atelectasia parcial de los lóbulos inferiores. Pequeños nódulos pulmonares izquierdos de naturaleza indeterminada. Linfonodos mediastínicos levemente aumentados de tamaño.